HALLAZGOS:
Traquea y árbol bronquial principal permeable. Foco de condensación en el segmento posterior del lóbulo superior derecho, sin broncograma aéreo y con zonas hipodensas en su espesor. Presenta efecto de masa sobre la cisura mayor la que se observa desplazada y de contorno convexo. Numerosos nódulos pulmonares bilaterales de menos de 5 mm. Focos de opacidades centrolobulillares agrupadas en LSI y LM. Superficies pleurales y pericardio sin alteraciones. Corazón de tamaño normal. Grandes vasos mediastínicos de trayecto y calibre normales. El tronco de la arteria pulmonar mide 23 mm. La aorta ascendente mide 30 mm. Adenopatias hiliares derechas, subcarinales y paratraqueales derechas de contornos mal definidos y algunas confluentes lo que sugiere compromiso extracapsular. Esqueleto torácico sin lesiones destructivas.

IMPRESIÓN:
Condensación del lobulo superior derecho de aspecto neoplásico. Nódulos pulmonares bilaterales compatibles con metástasis Adenopatías hiliares y mediastínicas. Las densidades centrolobulillares descritas pueden traducir embolía tumoral.